TC de tórax
Hallazgos: En región supra clavicular derecha, se observa hematoma de 7 x 4 cms. aproximadamente que se extiende por cara anterior del hemi tórax derecho, asociado a 2 imágenes de densidad metálica en su interior de hasta 6 mms. de diámetro máximo. Árbol traqueo bronquial de calibre conservado, permeable, con unas imágenes sugerentes de mucosidades en la tráquea proximal. Dos vías venosas centrales ingresando por vena yugular y subclavia izquierda con su extremo en vena cava superior. Vasos supraaórticos de configuración habitual. Tronco de la arteria pulmonar levemente dilatado alcanzando hasta 3 cm de diámetro máximo. No se identifican linfonodos mediastínicos aumentados de tamaño. Corazón aumento de tamaño. Aorta de aspecto tomográfico conservado. Pulmones adecuadamente insuflados, en segmento apical izquierdo y língula se identifican algunas opacidades mal definidas, con aspecto de vidrio esmerilado y algunas con características de relleno alveolar, no llegando a formar focos de condensación, probablemente residuales de patología pulmonar previa. En base derecha se observa un segmento atelectásico, asociado a mínimo derrame pleural, leve derrame pleural izquierdo asociado a pequeña atelectasia basal. No observo signos de neumotórax. Pequeño nódulo sub pleural en segmento lateral del lóbulo medio derecho, de hasta 4 mm de aspecto inespecífico.
Impresión: Hematoma de región supa e infra clavicular derecha, asociado a cuerpos extraños en su espesor. Leve cantidad de derrame pleural bilateral, asociado a atelectasias bibasales. Focos de vidrio esmerilado en campo pulmonar izquierdo, probablemente residuales de enfermedad pulmonar previa. Cardiomegalia.